Informe de TC de tórax

Descripción de hallazgos:
Tráquea y bronquios principales permeables. En el parénquima pulmonar hay compromiso difuso caracterizado por nódulos de distintos tamaños distribuidos al azar en ambos pulmones, de entre 1 y 6 mm. Leve engrosamiento septal en lóbulos superiores. Masa neoplásica del lóbulo inferior izquierdo paramediastínica que mide 9.4 cm en el plano trasaxial y 5.8 cm en el plano cefalo caudal, habría aumentado de tamaño con respecto a lo descrito en informe previo. Signos de una pleurodesis izquierda, con material hiperdenso en el plano pleural, no se observa derrame en este estudio. La aorta y la arteria pulmonar son de calibre normal, permeables. Corazón de tamaño normal. No hay derrame pericardio. Reservorio de quimioterapia pared torácica superior izquierda con extremo distal de catéter en tronco venoso izquierda con extremo distal de cateter en tronco venoso izquierdo, improntando su pared anterior. No observo lesiones óseas sospechosas.

Impresión diagnóstica:
Control de neoplasia pulmonar diseminada, con numerosas localizaciones secundarias conformando un patrón micronodular pulmonar difuso, de acuerdo a lo descrito en estudio previo la lesión primaria del lóbulo inferior izquierdo habría aumentado de tamaño.